TC de tórax

Hallazgos:
Nódulo de 5 mm. de diámetro en el segmento anterior del lóbulo superior derecho. Nódulo con atenuación en vidrio esmerilado mal definido de 7 mm. de diámetro en el segmento basal anterior del lóbulo inferior derecho. Bulas en el vértice del lóbulo superior derecho. Arbol tráqueo bronquial principal permeable. No se observa linfonodos mediastínicos aumentados de tamaño. Placas calcificadas en las paredes aórticas. Cámaras cardíacas de tamaño normal.

Impresión diagnóstica:
Nódulos de naturaleza indeterminada en el lóbulo superior derecho y lóbulo inferior derecho. Se sugiere control de estos, particularmente de aquel con atenuación en vidrio esmerilado del lóbulo inferior derecho. Bulas en el lóbulo superior derecho. Ateromatosis cálcica aórtica.